Tomografía computada de tórax

Descripción de hallazgos:
Vía aérea principal permeable. Bronquiectasias cilíndricas en los segmentos posterior del lóbulo superior derecho y superior del LID, con algunas impactaciones mucosas. Nódulo sólido intracisural derecho de 10 mm (imagen 184), compatible con linfonodo. Pequeño nódulos calcificados en el LID de hasta 4 mm, benignos. No se observa nódulos de morfología sospechosa. Atelectasia parcial del lóbulo medio. Mosaico de perfusión pulmonar bilateral, más acentuado a derecha. Bandas parenquimatosas bibasales. Cisura accesoria incompleta en el segmento apical del lóbulo superior derecho, como variante anatómica. No se identifica condensaciones, derrame pleural ni pericárdico. Tampoco signos de enfermedad pulmonar intersticial difusa. Corazón de tamaño normal. Grandes vasos mediastínicos permeables, de calibre normal, con ateromatosis aórtica y del tronco braquiocefálico, varias no calcificadas de superficie ulcerada en la aorta descendente. El tronco de arteria pulmonar mide 26 mm. No se observa linfonodos mediastínicos aumentados de tamaño, algunos calcificados en el hilio derecho. Adenopatía axilar derecha de 10 mm. Lesión esclerótica del aspecto anterolateral del 6° arco costal izquierdo compatible con enostosis. Cambios degenerativos de la columna dorsal. Ascenso de la unión esofagogástrica a través de una pequeña hernia hiatal de aproximadamente 14 mm.

Impresión:
Atelectasia parcial del lóbulo medio. Ateromatosis aórtica y de vasos supraaórticos. Adenopatía axilar derecha. Pequeña hernia hiatal.